TC de tórax
Hallazgos: Tráquea y bronquios principales permeables. Atelectasia cicatricial del LSI asociada a Bronquiectasias, sin cambios. En segmento superior del LII también se observa atelectasia cicatricial y bronquiectasias asociadas. Numerosas densidades centrolobulillares agrupadas con configuración en árbol en brote en todos los lóbulos pulmonares, de similar cuantía que en examen previo, de predominio en los segmentos apicales de ambos lóbulos superiores y segmentos superiores de lóbulos inferiores.y asociado a algunos focos de relleno alveolar. No se demostró lesiones pulmonares nuevas, ni cavitadas. Superficies pleurales y pericardio sin alteraciones. Principales vasos mediastínicos de calibre normales, estructuras mediastínicas desviadas a la izquierda.. No se observan linfonodos mediastínicos aumentados de tamaño. Pequeñas calcificaciones ganglionares paratraqueales. No se observan lesiones óseas traumáticas ni destructivas en el esqueleto toráxico.
Impresión diagnóstica: Nódulos centrolobulillares de configuración en árbol en brote de predominio en segmentos apicales de ambos lóbulos superiores y superiores de lóbulos inferiores, persistentes, asociados a atelectasias cicatriciales con bronquiectasias y algunas áreas de relleno alveolar. como principal diagnóstico diferencial considerar TBC activa.